Tomografía computada de tórax

Descripción de hallazgos:
Árbol traqueo bronquial principal permeable. No se observan focos de condensación. Pequeños nódulos pulmonares de 3 mm en segmento apicoposterior del lóbulo superior, lingular superior y basal lateral del lóbulo inferior a izquierda. Nódulo en vidrio esmerilado de 4 mm en segmento apical del lóbulo superior derecho. Fenómenos atelectásicos bibasales. Leve derrame pleural izquierdo. Grandes vasos mediastínicos de trayecto y calibre normales. Corazón de tamaño normal. No se observa derrame pericárdico. Linfonodos mediastínicos menores de 10 mm. Esqueleto torácico sin lesiones destructivas.

Impresión diagnóstica:
Leve derrame pleural izquierdo. Pequeños nódulos pulmonares izquierdos de naturaleza indeterminada.